TC de tórax
Hallazgos: Arbol traqueobronquial principal permeable. Moderado derrame pleural izquierdo asociado a atelectasia pasiva del lóbulo inferior izquierdo. Condensación con disminución de volumen en el segmento lingular superior y parte del inferior. No observo imágenes nódulos. Grandes vasos mediastínicos de trayecto y calibre conservado. Corazón de tamaño normal. Pericardio sin alteraciones. Adenopatías axilares derechas, mediastínicas, de cadena mamaria interna izquierda y paraesofágicas de hasta 15 mm. Nódulo en el lóbulo tiroideo izquierdo, que mide 38 mm. Foco de enostosis en la 11° vértebra dorsal.
Impresión: Adenopatías mediastínicas, de cadena mamaria izquierda, y axilares derechas. Moderado derrame pleural izquierdo asociado a atelectasia pasiva del lóbulo inferior izquierdo. Condensación y atelectasia parcial en la língula. Nódulo tiroideo izquierdo.